Tomografía computada de tórax
Hallazgos: Árbol traqueo-bronquial principal permeable. No se observa imágenes de condensación ni nódulos sospechosos. Corazón de tamaño conservado. Pericardio sin alteraciones. Grandes vasos mediastínicos de calibre conservado. No se observan linfonodos mediastínicos ni axilares aumentados de tamaño. Estructura ósea visible sin lesiones traumáticas ni destructivas evidentes.
Impresión diagnóstica: Sin hallazgos patológicos.